TC de tórax

Descripción de hallazgos:
Árbol tráqueo-bronquial principal permeable. Pulmones bien insuflados, sin imágenes de condensación. Nódulos sólidos de los segmentos basales lateral del LII, y del segmento superior del LID de 4, 2 y 3 mm respectivamente, sin cambios. No se observa derrame pleural. Apareció un linfonodo de 4 mm en el tejido adiposo epipericárdico derecho. Grandes vasos mediastínicos de trayecto y calibre normal. Corazón de tamaño normal, sin derrame pericárdico. Catéter de quimioterapia con reservorio en pared torácica derecha, y extremo distal en vena cava superior. Pequeño neumoperitoneo subdiafragmático derecho.

Impresión diagnóstica:
Linfonodo paracardiaco derecho aumentado de tamaño. Nódulos sólidos de naturaleza indeterminada, sin cambios. Neumoperitoneo laminar.